TOMOGRAFÍA COMPUTADA DE TÓRAX

HALLAZGOS:
Árbol tráqueo-bronquial principal permeable. Grandes vasos mediastínicos de trayecto y calibre normal. Aorta ascendente mide 32 mm, descendente 28 mm y tronco de arteria pulmonar mide 24 mm. Ateromatosis cálcica aórtica y coronaria Pulmones bien insuflados. Presenta un patrón de atenuación en mosaico con atrapamiento aéreo en fases espirativas. Pequeños nódulos basales posteriores bilaterales de hasta 3 mm de diámetro. Nódulo calcificado de 6 mm en segmento anterior del lóbulo superior izquierdo. No se observa derrame pleural. No se observa linfonodos mediastínicos aumentados de tamaño. Corazón de tamaño normal.

IMPRESIÓN:
Signos de obstrucción de la vía aérea pequeña. Podría estar en el contexto de una neumonitis por hipersensibilidad. Ateromatosis cálcica aórtica y coronaria